Descripción de hallazgos:
Artefactos de movimiento que degradan la calidad de la imagen. Árbol tráqueo-bronquial principal permeable. No hay focos de condensación. Nódulo pulmonar de 6 mm en el segmento apical del LID, sin cambios (imagen 133). Ha aparecido un nódulo de 2 mm en este mismo segmento (imagen 121). Dos nódulos de 2 mm en el segmento basal lateral del LII, sin cambios (imagen 144). Opacidades parenquimatosas lineales bibasales de aspecto cicatricial o atelectásico. No se observa derrame pleural. Superficies pleurales lisas. Corazón de tamaño aumentado. Grandes vasos mediastínicos de trayecto y calibre normal. No se observa linfonodos mediastínicos aumentados de tamaño. No se aprecia lesión destructiva del esqueleto torácico. Calcificaciones omentales, probablemente adenopatías.

Impresión:
Nódulos pulmonares de comportamiento benigno (sin cambios por más de 2 años). Aparición de un nódulo del LID, de naturaleza indeterminada. Cardiomegalia.